Tomografía computada de tórax

Descripción de hallazgos:
Árbol tráqueo-bronquial principal permeable. Secreciones traqueales. Leve dilatación bronquial cilíndrica en el LII. Grandes vasos mediastínicos de trayecto y calibre normal. La aorta tiene un diámetro de 42 mm en su segmento ascendente, y de 28 mm en el descendente. Presenta calcificaciones parietales. El tronco de la arteria pulmonar mide 28 mm. Pulmones bien insuflados, sin imágenes de condensación. Banda atelectásica en lóbulo inferior derecho. 2 nódulos de 3 y 5 mm sólido en segmento posterior del lóbulo superior derecho. No se observa derrame pleural. Placa pleural apical derecha de 9 x 35 x 2 mm. No se observa linfonodos mediastínicos aumentados de tamaño. Corazón de tamaño normal. Pericardio sin alteraciones. En forma incidental de observa lesión quística de 47 mm de diámetro de origen incierto en riñón izquierdo. Cambios degenerativos de columna dorsal y escoliosis.

Impresión:
Pequeños nódulos derechos de naturaleza indeterminada. Leve dilatación bronquial cilíndrica en el lóbulo inferior izquierdo. Banda atelectásica de lóbulo inferior derecho. Lesión de aspecto quístico en riñón izquierdo.